Hallazgos:
Árbol traqueo-bronquial principal permeable. Moderado enfisema centrolobulillar difuso y paraseptal de predominio apical. Bandas de engrosamiento pleural hacia apical, de aspecto cicatricial. En el segmento apical del LSD se observa una gruesa banda parenquimatosa que se extiende desde la pleura apical hasta bronquio para segmento apical del LSD, la cual presenta en el plano axial morfología nodular con bordes espiculados. Llama la atención que el bronquio apical está obliterado. Además se observa una opacidad nodular, en vidrio esmerilado, de 6 mm de diámetro en el mismo segmento del LSD (imagen 57). No se observan imágenes de condensación. Corazón de tamaño normal. Calcificaciones en la válvula aórtica. Pericardio sin alteraciones. Grandes vasos mediastínicos de trayecto y calibre normales. El tronco de la arteria pulmonar mide 23 mm. Placas de ateroma calcificadas en la aorta torácica y arterias coronarias. No se observan linfonodos mediastínicos ni hiliares aumentados de tamaño. Cambios degenerativos de la columna dorsal. Lesión lítica de columna lumbar de aspecto secundario. Pectus excavatum.

Impresión diagnóstica:
Moderado enfisema centrolobulillar y paraseptal difuso, bilateral. Banda parenquimatosa de aspecto cicactricial superior derecha con un contorno nodular en espesor, sospechosa de una lesión neoplásica. Ateromatosis coronaria y aórtica.